TC DE TÓRAX
DESCRIPCIÓN DE HALLAZGOS: Adquisición en espiración, lo que disminuye la calidad de imagen. Vía aérea principal permeable. Traqueostomía. Secreciones en la vía aérea proximal a la traqueostomía y en el origen del bronquio fuente derecho. Atelectasias segmentarias bibasales. No se observa focos de condensación ni nódulos sospechosos. Imágenes irregulares pleuroparenquimatosas apicales bilaterales, pudieran corresponder a cambios post actínicos. No se observa derrame pleural. Grandes vasos mediastínicos permeables. Placas de ateroma calcificadas parietales aórticas y en troncos supraaórticos, especialmente en la AC común derecha. Corazón de tamaño normal. Leve cantidad de líquido pericárdico. No se observa linfonodos mediastínicos menores de 10 mm. Esqueleto torácico sin lesiones destructivas.
IMPRESIÓN: Atelectasia bibasales. Leve derrame pericárdico. Ateromatosis aórtica y de troncos supraaórticos.